TC DE TÓRAX

HALLAZGOS:
Árbol tráqueo-bronquial principal permeable. No se han agregado focos de condensación o nódulos mayores de 3 mm. Mínimo enfisema centrolobulillar. Superficies pleurales sin alteraciones. Corazón de tamaño normal. Prótesis valvular mitral. Grandes vasos mediastínicos de trayecto y calibre normales. Placas parietales aórticas calcificadas. No se observan linfonodos mediastínicos aumentados de tamaño. Esqueleto torácico sin lesiones. Suturas de esternotomía continuas.

IMPRESIÓN:
Examen sin hallazgos sugerentes de diseminación en el tórax.